INFORME DE TC DE TÓRAX
DESCRIPCIÓN DE HALLAZGOS: Aorta torácica de calibre y trayecto normal, sin disección, hematomas murales, placa ulcerada, área de estenosis ni aneurismas. Normal nacimiento de los troncos arteriales supraaórticos. Arteria pulmonar de calibre normal, mide 22 mm. No se observan defectos de llene que sugieran trombos. Principales venas torácicas permeables. Corazón de tamaño normal, con relación VD/VI < 1. No se observa derrame pericárdico. No se identifican adenopatías mediastínicas ni axilares. Pulmones adecuadamente insuflados. No se observan focos de condensación ni nódulos sospechosos. Pleura normal. Esófago de grosor conservado. Estructura ósea sin lesiones. Hernia diafragmática posterior con contenido adiposo. Lesión focal hepática hipodensa en el segmento III mide 12 mm, que impresiona con realce nodular periférico discontinuo, posiblemente hemangioma. Quiste hepático de 7 mm en el segmento VII.
IMPRESIÓN DIAGNÓSTICA: Sin evidencias de síndrome aórtico agudo.